Tomografía computada de tórax
Hallazgos: Tráquea y bronquios fuentes permeables. Grandes vasos mediastínicos de calibre y trayecto conservado. Pulmones bien insuflados. No se observa condensaciones ni nódulos. Superficies pleurales sin alteraciones. Corazón de tamaño conservado. Pericardio sin alteraciones. No se observa linfonodos mediastínicos aumentados de tamaño. Esófago sin áreas de engrosamiento. Espondilosis dorsal.
Impresión: Examen sin hallazgos de significado patológico.